Informe de TC de tórax
Hallazgos: Vía aérea central permeable. Parénquima pulmonar adecuadamente insuflado, presentando tenues opacidades en vidrio esmerilado de predominio en lóbulos superiores. No hay derrame pleural ni pericárdico. Corazón y los vasos mediastínicos son de calibre y configuración normales. No hay adenopatías hiliares ni mediastínicas. Nódulo hipodenso del lóbulo tiroideo izquierdo. No se demostró lesiones óseas destructivas torácicas.
Impresión diagnóstica: Sin evidencia de diseminación torácica de primario conocido. Signos de bronquiolitis respiratoria, vinculada al hábito tabáquico.